INFORME DE TC DE TÓRAX
HALLAZGOS: Adecuada opacificación de arteria pulmonar y sus ramas. Tronco de arteria pulmonar de calibre normal (2 cms). Defecto de llene compatible con trombo en arterias para el segmento superior del lóbulo superior derecho, segmento basal posterior del lóbulo inferior derecho y segmento basal posterior del lóbulo inferior izquierdo. Aorta toracica con placas ateromatosas calcicas a nivel del cayado. Árbol tráqueo-bronquial principal permeable. Grandes vasos mediastínicos de trayecto y calibre normal. Corazón de tamaño normal, relación ventrículo derecho/izquierdo menor a 1. No se observa derrame pericárdico. Pulmones bien insuflados, sin sombras de condensación ni nódulos. No se observa derrame pleural. No se observa linfonodos mediastínicos aumentados de tamaño.
IMPRESIÓN DIAGNÓSTICA: Tromboembolismo pulmonar para los segmentos descritos, sin signos de hipertension pulmonar ni sobrecarga ventricular. Ateromatosis calcica de aorta toracica.